TC de tórax
Hallazgos: Se logra adecuada opacificación de la arteria pulmonar y de sus ramas principales no identificando defectos de llene compatibles con trombos. Corazón de tamaño normal, con adecuada relación de las cámaras ventriculares. Tronco de la arteria pulmonar de calibre normal. Resto de grandes vasos mediastínicos de calibre conservado. Superficies pleurales y pericardio sin alteraciones. Vía aérea central principal permeable. Focos de condensación y opacidades en vidrio esmerilado bilaterales de predominio periférico , en todos los lóbulos pulmonares, con algunos focos de morfología redondeada. Nódulo pulmonar en lóbulo inferior derecho (imagen 209) de 9 mm. Adenopatías hiliares y paratraqueales bilaterales, las de mayor tamaño hiliares derechas de hasta 14 mm. Esqueleto torácico sin lesiones agresivas evidentes.
Impresión: Estudio sin evidencia de tromboembolismo pulmonar. Hallazgos altamente sugerentes de neumonía covid 19. Nódulo pulmonar derecho, indeterminado.